TOMOGRAFÍA COMPUTADA DE TÓRAX

HALLAZGOS:
Examen limitado por artefacto de movimiento respiratorio y estudio en expiración. Adecuado contraste de arteria pulmonar y ramas principales. No se observa defectos de llene sugerentes de trombos. Tronco de la arteria pulmonar de calibre conservado. Corazón globalmente aumentado de tamaño, con una relación VD-VI menor a 1. Calcificaciones en plano valvular aórtico y mitral y en arterias coronarias. Leve cantidad de líquido pericárdico. Signos de edema del intersticio axial peribroncovascular. Condensación y atelectasia parcial de los lóbulos inferiores. Moderado derrame pleural bilateral. Aorta torácica de calibre conservado, con placas de ateroma parietales calcificadas. Engrosamiento parietal asimétrico del esófago distal, que pudiera estar dado por várices esofágicas. Tráquea y bronquios fuentes permeables. Signos de daño hepático crónico asociado a esplenomegalia y moderada cantidad de líquido libre peritoneal perihepático y peri-esplénico.

IMPRESIÓN:
Examen sin evidencias de tromboembolismo pulmonar. Cardiomegalia global. Edema pulmonar intersticial. Ateromatosis cálcica aórtica y de arterias coronarias. Condensación y atelectasia de los lóbulos inferiores. Moderado derrame pleural bilateral. Signos de daño hepático crónico, con estigmas de hipertensión portal.